Hallazgos:
Tráquea y bronquios permeables. Lobectomía inferior derecha. Enfisema pulmonar sin cambios. No se observan focos de condensación ni nódulos sospechosos. No se observa derrame pleural. Corazón y grandes vasos mediastínicos sin cambios. No se observan adenopatías hiliares o mediastínicas. Bocio multinodular. No se observan lesiones óseas.

Impresión diagnóstica:
Neoplasia pulmonar operada. Examen sin cambios al comparar con estudio previo.